Informe de TC de tórax

Hallazgos:
Voluminosa hernia hiatal por deslizamiento, que contiene la totalidad del estómago y mide 16 cm, correspondiendo a imagen hidroaérea visible en radiografía reciente. Tráquea y bronquios principales permeables. Parénquima pulmonar poco expandido, presenta atelectasia compresiva de la región medial de ambos lóbulos inferiores en relación a la hernia ya descrita. Derrame laminar en la cavidad pleural izquierda, no se demostró nódulos pleurales. Corazón desplazado a anterior, de calibre conservado, vasos del mediastino de calibre normal. Calcificación moderada del arco aórtico. Aorta descendente marcadamente tortuosa. Fenómenos degenerativos de la columna dorsal.

Impresión diagnóstica:
Voluminosa hernia hiatal. Derrame laminar izquierdo. Ateroma de la aorta torácica.